Tomografía computada de tórax

Descripción de hallazgos:
Vía aérea principal permeable. Secreciones en el lumen de la tráquea y bronquio fuente izquierdo. No se observa focos de condensación ni nódulos pulmonares sospechosos. Focos de fibrosis pulmonar derecho y en el segmento basal lateral de izquierdo. No ha derrame pleural laminar bilateral. Superficie pleural lisa. Grandes vasos mediastínicos permeables. Dilatación de la aorta ascendente hasta 44 mm. Calcificaciones parietales aórticas en el origen de los troncos supraaórticos. Corazón de tamaño normal, no se observa derrame pericárdico. Linfonodos mediastínicos menores de 10 mm. Engrosamiento parietal concéntrico del esófago distal. Esqueleto torácico sin lesiones destructivas.

Impresión:
Derrame pleural laminar bilateral. Engrosamiento parietal del esófago distal de aspecto neoplásico. Dilatación de aorta ascendente. Ateromatosis aórtica. Fibrosis pulmonar focal bibasal.